Informe de TC de tórax
Hallazgos: Árbol traqueobronquial principal permeable, desviación de la tráquea hacia derecha. Derrame pleural izquierdo moderado que ocupa casi el 50% del hemitórax. Derrame pleural derecho leve. Atelectasia parcial de predominio en lóbulo inferior derecho e inferior izquierdo aociado al derrame. Vidrio esmerilado en segmento posterior del lóbulo superior derecho, anterior y apico-posterior del lóbulo superior izquierdo. Corazón aumentado de tamaño a expensas de las cavidades izquierdas. Secuela isquémica en el VI.. Pericardio sin alteraciones. Grandes vasos mediastínicos de calibre y trayecto normales. Calcificaciones parietales en aorta ascendente, arco aórtico y aorta descendente. Adenopatía paratraqueal derecha de 12 mm. Adenopatía cervical inferior izquierda de 12 mm en el eje menor. Hipercifosis y espondilosis dorsal.
Impresión: Derrame pleural izquierdo moderado y derrame pleural derecho leve asociado a atelectasias descritas. Adenopatía paratraqueal derecha y cervical inferior izquierda. Cardiomegalia. Secuela isquémica del VI. Aterosclerosis aórtica y coronaria.